TOMOGRAFÍA COMPUTADA DE TÓRAX

DESCRIPCIÓN DE HALLAZGOS:
Árbol traqueo-bronquial principal permeable. Pulmones adecuadamente insuflados, sin imágenes de condensación. No se observa nodulos pulmonares sospechosos mayores de 3 mm. Superficies pleurales y pericardio sin alteraciones. Corazón de tamaño normal. Grandes vasos mediastínicos de trayecto y calibre normales. El tronco de la arteria pulmonar mide 20mm. No se observan linfonodos mediastínicos aumentados de tamaño. Esqueleto torácico sin lesiones.

IMPRESIÓN:
Sin hallazgos patológicos significativos